Tomografía computada de tórax

Hallazgos:
Vía aérea principal permeable, leve engrosamiento difuso de las paredes bronquiales. Enfisema pulmonar paraseptal leve. No se observa focos de condensación ni nódulos pulmonares de aspecto sospechoso. Tampoco derrame pleural. Algunos micronódulos periféricos tenues en los lóbulos superiores, que pueden reflejar bronquiolitis respiratoria en relación a hábito tabáquico. Grandes vasos mediastínicos de calibre normal, no se observa calcificaciones en la aorta ascendente. Corazón de tamaño normal. Arterias coronarias dilatadas, con calcificaciones parietales difusas. No se observa derrame pericárdico. Foco de reemplazo adiposo en el tercio apical lateral del VI. No se observan adenopatías ni lesiones óseas de aspecto agresivo. Distancia mínima de la tabla interna del esternón al pericardio de 9 mm.

Impresión:
Ateromatosis coronaria. Enfisema pulmonar.